Informe de TC de tórax

Descripción de hallazgos:
Cáncer gástrico avanzado en quimioterapia, control de tratamiento, adenopatías cervicales. Se compara con examen de agosto de 2019. Hallazgos. Vía aérea principal permeable. Ha aparecido un foco de vidrio esmerilado en el segmento posterior del lóbulo superior derecho y una condensación nodular asociada a leve dilatación bronquiolar periférica en el segmento superior del lóbulo inferior izquierdo. No se observa derrame pleural. Grandes vasos mediastínicos permeables. Placas de adenoma parietales no calcificadas en aorta descendente y origen de la arteria subclavia izquierda, no significativa. Corazón de tamaño normal. No se observa derrame pericárdico. No se observaron adenopatías mediastínicas. Reservorio de quimioterapia subcutáneo pectoral izquierdo, con extremo de catéter insinuado en vena cava superior. Asimetría en las prótesis mamarias, la prótesis izquierda de menor volumen y con pérdida de su morfología. Persiste compromiso osteoblástico difuso. No se observa fracturas.

Impresión:
Aparición de foco de vidrio esmerilado en el lóbulo superior derecho y de condensación nodular en el lóbulo inferior izquierdo, pudieran ser de origen inflamatorio. Se sugiere controlar. Resto sin variaciones significativas.